Tomografía computada de tórax

Descripción de hallazgos:
Se realiza estudio angiográfico gatillado de la aorta torácica. Aorta torácica permeable. Presenta las siguientes medidas: Segmento Medida (mm) Anillo valvular aórtico 36 x 29 Porción sinusal 38 x 39 x 41 Unión sino-tubular 34 x 35 Aorta ascendente proximal 37 x 40 Aorta ascendente distal 37 x 34 Arco aórtico transverso 32 x 33 Arco aórtico distal 33 x 33 Istmo 32 x 32 Aorta descendente 30 x 30 Aorta infradiafragmática 28 x 26 Aorta a la altura del tronco celíaco 27 x 25 Aorta a la altura de la arteria mesentérica superior 25 x 26 Aorta a la altura de las arterias renales 24 x 22 Aorta infrarrenal 19 x 21 Válvula aórtica tricúspide, con esclerosis cálcica de sus velos. Orígenes de los troncos supraaórticos, tronco celíaco, arteria mesentérica superior, arterias renales y arteria mesentérica inferior permeables, sin estenosis significativa. Dilatación de arterias bronquiales hasta 3.8 mm, que emergen desde la arteria subclavia derecha y de la aorta descendente proximal. Marcapasos superficial al músculo pectoral izquierdo, con electrodos en orejuela y ventrículo derechos. Tronco de la arteria pulmonar de calibre normal. Corazón de tamaño normal. Aumento de grosor de las paredes del VI hasta 16 mm. Ateromatosis cálcica de las arterias coronarias. Linfonodos mediastínicos de tamaño normal. Superficies pleurales y pericardio sin alteraciones. Árbol traqueo-bronquial principal permeable. Pulmones sin imágenes de condensación. Nódulo sólido de 3 mm en el segmento basal anteromedial del lóbulo inferior izquierdo (imagen 208), sin cambios. No se observa nódulos sospechosos. Pequeños nódulos calcificados en el segmento basal posterior del lóbulo inferior derecho, benignos. Lesión osteolítica de bordes escleróticos bien delimitada de 18 mm en el octavo arco costal anterior derecho, de aspecto no agresivo. Nódulos hipodensos tiroideos bilaterales de hasta 10 mm. Pequeña hernia hiatal por deslizamiento. Quistes renales simples bilaterales, de hasta 89 mm a izquierda. Hernia de la pared lateral derecha del abdomen, conteniendo parte del segmento hepático VI. Algunos divertículos en el ángulo esplénico del colon, sin signos de complicación.

Impresión:
Signos de valvulopatía aórtica. Mínima dilatación de la raíz aórtica. Hipertrofia ventricular izquierda. Dilatación de arterias bronquiales. Ateromatosis coronaria. Pequeña hernia hiatal. Quistes simples renales bilaterales, Bosniak I. Hernia de la pared lateral derecha del abdomen, sin signos de complicación.